Tomografía computada de tórax
Hallazgos: Vía aérea principal permeable. Nódulo subsólido mixto peribroncovascular en el segmento superior del lóbulo inferior izquierdo de aproximadamente 23 x 24 mm, con un componente sólido delimitable de aproximadamente 13 mm. Superficie pleural lisa, sin derrame. Nódulo hipodenso en el lóbulo tiroideo izquierdo de 17 mm y otro nódulo heterogéneo en el mismo lóbulo de 21 mm. Grandes vasos mediastínicos permeables y de calibre conservado. Calcificaciones parietales aórticas y en el origen de los troncos supraaórticos. Corazón de tamaño normal. No se observa derrame pericárdico. No se observa adenopatías. Esqueleto torácico sin lesiones de aspecto agresivo.
Impresión diagnóstica: Nódulo subsólido del lóbulo inferior izquierdo, que puede ser de origen inflamatorio o neoplásico. Ateromatosis aórtica. Nódulos tiroideos izquierdos.